TC de tórax
Hallazgos: Árbol tráqueo bronquial principal permeable. No se observa imágenes de condensación. Pequeños nódulos pulmonares en el segmento basal posterior del LID de 4 mm (imagen 171), língula de 3 mm (imagen 172), segmento basal posterior del LII de 2 mm (imagen 212) y segmento basal posterior del LII de 3 mm (imágenes 238), sin cambios. No se observa nuevos nódulos. No se identifica derrame pleural. Corazón de tamaño normal. No se observa derrame pericárdico. Grandes vasos mediastínicos de trayecto y calibre conservado. Placas de ateroma calcificadas del arco y porción descendente de la aorta. Lesión quística, de 18 x 12 mm del mediastino prevascular, compatible con un divertículo pericárdico, sin modificaciones. No se observa linfonodos mediastínicos ni axilares aumentados de tamaño. No se observa lesiones óseas traumáticas ni destructivas evidentes. Reservorio de quimioterapia en el plano subcutáneo supraclavicular izquierdo, con extremo distal en vena innominada.
Impresión: Pequeños nódulos pulmonares, estables. Divertículo pericárdico. Ateromatosis aórtica.